Informe de TC de tórax
Descripción de hallazgos: Vía aérea principal permeable. No se observa focos de condensación ni nódulos pulmonares sospechosos. No se observa derrame pleural. Grandes vasos mediastínicos permeables de calibre conservado. Corazón de tamaño normal. Linfonodos mediastínicos de tamaño normal, algunos calcificados, así como en hilio pulmonar izquierdo. No se observa adenopatías axilares. Reservorio subcutáneo en región pectoral izquierda con catéter con extremo distal en vena cava superior. Esqueleto torácico sin lesiones destructivas.
Impresión diagnóstica: Sin evidencias de recidiva de enfermedad de base.